Tomografía computada de tórax

Descripción de hallazgos:
Vía aérea principal permeable. Leve derrame pleural bilateral, algo mayor a derecha. Atelectasia parcial de los segmentos basales de los lóbulos inferiores. No se observa focos de condensación. Engrosamiento septal liso pulmonar bilateral y del intersticio axial, con algunas opacidades en vidrio esmerilado peribroncovasculares. No se identifica nódulos mayores de 5 mm. Dilatación del tronco de la arteria pulmonar, mide 38 mm. Calcificaciones parietales aórticas. Corazón con dilatación de la aurícula izquierda. No se observa derrame pericárdico. Calcificaciones en arterias coronarias. Cambios quirúrgicos de revascularización miocárdica. Marcapasos en región pectoral izquierda, con extremos de electrodos en VD y a través del seno coronario en VI. Algunos linfonodos mediastínicos paratraqueales superiores e inferiores derechos de hasta 16 mm. Signos de edema de partes blandas de la pared torácica. Sin lesiones óseas de carácter agresivo. Alambres de esternotomía. Fractura del 7mo arco costal izquierdo, con signos de consolidación en evolución.

Impresión:
Leve derrame pleural bilateral. Signos de edema pulmonar. Adenopatías mediastínicas derechas. Signos de hipertensión pulmonar. Dilatación de aurícula izquierda. Ateromatosis aortocoronaria.